Tomografía computada de tórax

Descripción de hallazgos:
Árbol traqueobronquial principal permeable. No se observan imágenes de condensación ni nódulos sospechosos. Tenue retículo subpleural posterior bilateral, probablemente por hipoventilación. Pequeño quiste aéreo de pared fina de 5 mm basal posterior del lóbulo inferior derecho. Superficies pleurales sin alteraciones. No se observa derrame pleural. Corazón con aumento de tamaño de la aurícula izquierda. Calcificaciones gruesas de los planos valvulares aórtico y mitral, con un índice de Agatston de válvula aórtica de 8179 UH. Calcificaciones de vasos coronarios. Moderado derrame pericárdico, alcanza espesor de 14 mm. Grandes vasos mediastínicos de calibre trayecto normales. Ateromas calcificados de la aorta y vasos supraaórticos. No se observan linfonodos mediastínicos ni hiliares aumentadas de tamaño. Esqueleto torácico sin lesiones destructivas, distancia mínima de la tabla interna del esternón al pericardio de 3 mm, medido a nivel de la apófisis xifoides. Hallazgos: Signos de valvulopatía aórtica y esclerosis cálcica del anillo mitral. Ateromatosis aortocoronaria y de vasos supraaórticos. Moderado derrame pericárdico. Dilatación de aurícula izquierda.